Informe de TC de tórax
Hallazgos: Árbol traqueo-bronquial principal permeable. No se observa condensaciones. Alteración de la arquitectura pulmonar caracterizada por retículo fino, intra lobulillar, aumento de la densidad en vidrio esmerilado, y marcadas bronquiectasias y bronquiolectasias por tracción. pequeñas áreas de panalización subpleural, que no constituyen el hallazgo predominante. La alteraciones se distribuyen comprometiendo ambos lóbulos superiores como inferiores, inclusive en el parénquima peribroncovascular. Nódulos solidos de 7mm y 9 mm en segmento posterior del LSD (imagen 76, 84), Superficies pleurales y pericardio sin alteraciones. Corazón de tamaño normal. Aorta y arteria pulmonar de trayecto y calibre normales. Calcificaciones parietales de la aorta. Linfonodos mediastínicos hasta 9 mm paraortico, prevascular y paratraqueal inferior derecho. Esqueleto torácico sin lesiones traumáticas ni infiltrativas evidentes.
Impresión: Enfermedad intersticial pulmonar con elementos de fibrosis, de patrón inconsistente con UIP; dentro de sus diagnósticos diferenciales considerar neumonitis por hipersensibilidad crónica. Enfisema pulmonar leve. Nódulos pulmonares de aspecto inespecífico, se sugiere controlar. Ateromatosis aórtica.